HALLAZGOS: Examen técnicamente adecuado, con buena opacificación de la arteria pulmonar y sus ramas. No se observa defectos de llene en el árbol arterial pulmonar compatibles con trombos. Tronco de la arteria pulmonar de 25 mm de diámetro. Cámaras cardiacas de tamaño conservado, con relación VD/VI < 1. Restantes vasos mediastínicos sin alteraciones. No se observa linfonodos mediastínicos aumentados de tamaño. Árbol traqueo-bronquial principal permeable. Ascenso del hemidiafragma izquierdo, con atelectasias basales en material de sutura en el lóbulo inferior izquierdo. Leve engrosamiento pleural basal izquierdo de aspecto residual postquirúrgico. No se identifican nódulos mayores de 4 mm. Esqueleto torácico sin lesiones infiltrativas evidentes. Reservorio en región pectoral derecha con extremo distal en vena cava superior.
IMPRESIÓN: Examen sin evidencias de tromboembolismo pulmonar. Cambios postquirúrgicos en el lóbulo inferior izquierdo.